Informe de TC de tórax
Antecedentes: Empiema pleural.
Hallazgos: Tráquea y bronquios permeables. Extenso derrame pleural izquierdo loculado. Leve engrosamiento pleural con el uso de contraste. Burbuja de gas aislada en el espesor del derrame. Atelectasia completa del lóbulo inferior y parcial del lóbulo superior izquierdo. Focos de aumento atenuación en vidrio esmerilado en el lóbulo superior y foco de condensación en el segmento posterior de este mismo lóbulo. No se observan nódulos pulmonares mayores de 3 mm. Derrame pleural derecho marginal y atelectasia pasiva posterior. Aorta torácica de trayecto y calibre normal. Tronco la arteria pulmonar de calibre conservado. Corazón de tamaño normal. Leve cantidad líquido pericárdico. Linfonodos mediastínicos levemente aumentados de tamaño, parcialmente en el lado izquierdo.
Impresión: Extenso derrame pleural izquierdo loculado. Atelectasia del lóbulo superior e inferior izquierdo asociado. Focos de vidrio esmerilado y relleno alveolar en el lóbulo superior derecho, posiblemente inflamatorios.